TC DE TÓRAX

HALLAZGOS:
Árbol tráqueo bronquial principal permeable. Estructuras vasculares mediastínicas sin alteraciones. Cámaras cardíacas de tamaño normal. Los nódulos identificados en examen previo, ubicado en segmento apicoposterior del lobulo superior izquiero y en segmento superior del lobulo inferior izquierdo, se mantienen estables, sin cambios. No han aparecido nuevos nódulos pulmonares. No se identifica derrame pleural ni neumotórax. No se identifican linfonodos mediastínicos aumentados de tamaño.

IMPRESIÓN DIAGNÓSTICA:
Nódulos pulmonares pequeños de naturaleza indeterminada, sin cambios.